Tomografía computada de tórax
Hallazgos: Vía aérea principal permeable. No se observa focos de condensación ni nódulos pulmonares sospechosos. Opacidades en vidrio esmerilado peribroncovasculares en el segmento apical del lóbulo superior derecho y en el segmento superior del lóbulo inferior derecho. No se observa derrame pleural. Grandes vasos mediastínicos permeables. Placas de ateroma parietales mixtas aórticas y en troncos supraaórticos. Corazón de tamaño conservado. Calcificaciones en arterias coronarias. Linfonodos mediastínicos de tamaño normal. Reservorio subcutáneo pectoral derecho con catéter con extremo distal en vena cava superior. Esqueleto torácico sin lesiones destructivas.
Impresión diagnóstica: Examen sin evidencias de diseminación de enfermedad de base. Opacidades en vidrio esmerilado pulmonares derechas, que pueden ser de origen inflamatorio. Ateromatosis aorto-coronaria.